Descripción de hallazgos: Tráquea y bronquios permeables. Tubo de drenaje pleural ingresando por la región basal lateral del hemitórax derecho con extremo en la región apical. Leve neumotórax derecho actual. Bandas atelectásicas basales bilaterales mayor en el lado derecho. No se observan bulas o quistes pulmonares. Grandes vasos de trayecto y calibre conservado. Corazón de tamaño normal. Pericardio sin alteraciones. Linfonodos hiliares y mediastínicos normales.
Impresión: Neumotórax derecho en tratamiento.